Informe de TC de tórax
Descripción de hallazgos: Tráquea y bronquios de calibre normal, permeables. Banda atelectásica subsegmentaria en lóbulo inferior izquierdo. No se identifican lesiones nodulares pulmonares ni áreas de condensación. No hay evidencia derrame pleural. Corazón de tamaño normal. Arteria pulmonar de calibre conservado. Aorta de calibre y trayecto normales. Tronco vasculares supraaórticos sin alteraciones. Leve aumento de la densidad del timo, sin cambios No se han agregado adenopatías en mediastino. Pectus excavatum. No se han agregado lesiones óseas destructivas. Desviación dextroconvexa de la columna dorsal.
Impresión diagnóstica: Control de Ca colorrectal. Examen sin evidencias de diseminación al tórax por su enfermedad de base. No hay variación respecto del control tomográfico previo.